Hallazgos:
Árbol traqueo-bronquial principal permeable. Tubo endotraqueal con extremo a 20 mm de la carina. Sonda enteral avanzada a abdomen. Catéteres subclavio y yugular derechos con extremos distales a nivel de la aurícula derecha. Moderado derrame pleural bilateral, con densidad de líquido. Atelectasias completa del LID y casi total del LII. No se observan nódulos pulmonares sospechosos. Corazón de tamaño normal. No se observa derrame pericárdico. Grandes vasos mediastínicos de trayecto y calibre normales. Calcificaciones parietales en aorta y coronarias. No se observan linfonodos mediastínicos aumentados de tamaño. Cambios degenerativos en columna dorsal y tornillos de osteosíntesis en cuerpos vertebrales cervicales inferiores.

Impresión diagnóstica:
Moderado derrame pleural bilateral. Atelectasias bibasales. Ateromatosis cálcica aorto-coronaria.